Tomografía computada de tórax

Descripción de hallazgos:
Tráquea y bronquios principales permeables. Bronquio traqueal para el segmento apical del lóbulo superior derecho. Pulmones adecuadamente insuflados. No se observan nódulos ni focos de condensación. Vasos mediastínicos de calibre y trayecto normales. No se observan linfonodos mediastinicos, hiliares ni parietales aumentados de tamaño. Corazón de tamaño normal. No se observa derrame pleural ni pericárdico. Estructura ósea sin hallazgos significativos.

Impresión:
Examen sin hallazgos patológicos.